Descripción de hallazgos: Tráquea y bronquios principales de calibre conservado y permeable. Aorta y vasos supra-aórticos de calibre conservado y permeables. Tronco de arteria pulmonar de adecuado calibre, hasta 29 mm de diámetro, permeable. Cavidades cardíacas sin alteraciones. Leve ateromatosis de arterias coronarias. No se observa linfonodos mediastínicos aumentados de tamaño. Esófago toráxico sin alteraciones. Parénquima pulmonar de adecuada densidad, pequeño nódulo de 3 mm en segmento ápico posterior izquierdo y otro de 2 mm en el segmento medial del lóbulo medio, sin cambios respecto a examen previo. No se observa condensaciones. No se observa derrame pleural ni neumotórax. En los cortes abdominales superiores se observa un cálculo parcialmente calcificado en vesícula biliar.
Impresión: Nódulos pulmonares bilaterales sin cambios respecto a examen previo. Ateromatosis cálcica, aórtica y de arterias coronarias. Colelitiasis.